Hallazgos:
Árbol traqueo-bronquial principal permeable. Grandes vasos mediastínicos de calibre y trayecto normal. Calcificaciones parietales aórticas. Algunas bandas atelectásicas en lóbulos superiores. Nódulo pulmonar calcificado de 5 mm en el LSD, benigno. No se observa derrame pleural ni neumotórax. No se identifica adenopatías mediastínicas. Pequeño linfonodo hiliar derecho de 5 mm, sin cambios. Corazón de tamaño normal. Calcificaciones coronarias. No se observan lesiones óseas torácicas destructivas Bocio, de predominio derecho, con nódulos bilaterales, algunos con calcificaciones gruesas, que determina leve disminución de calibre de la tráquea superior. Catéter central derecho con extremo distal en vena cava superior.

Impresión diagnóstica:
Examen sin evidencias de diseminación torácica de patología de base. Bandas atelectásicas en lóbulos superiores. Bocio nodular. Ateromatosis aortocoronaria.